Informe de TC de tórax
Hallazgos: Tráquea y bronquios permeables, de calibre conservado. No se observan focos de condensación ni nódulos sospechosos. Aumento de atenuación en vidrio esmerilado y retículo periférico bilateral, con predominio en las regiones medias. Se asocia a algunas bronquioloectasias, sin panalización. No se observa derrame pleural. Aorta torácica de trayecto y calibre conservado. Leve aumento calibre de la arteria pulmonar, mide 31 mm. Placas de ateroma en el territorio coronario izquierdo. Corazón de tamaño normal. No se observan adenopatías hiliares o mediastínicas. Linfonodos cervicales inferiores y axilares normales. Estructura ósea sin lesiones destructivas o infiltrativas. .
Impresión diagnóstica: Examen sin hallazgos sugerentes de diseminación en el tórax. Signos de enfermedad pulmonar intersticial inicial. Leve aumento de calibre del tronco de la arteria pulmonar Aterosclerosis coronaria.